Tomografía computada de tórax

Hallazgos:
Árbol tráqueo bronquial principal permeable. En la opacidad nodular descrita en estudio radiográfico previo, corresponde a un nódulo de 6 mm, casi completamente calcificado ubicado en límite entre segmentos anterior y superior del lóbulo superior derecho, hay dos pequeños nódulos satélite densamente calcificado, de menos de 2 mm adyacente a este último descrito. Nódulo calcificado de 2 mm en segmento medial del lóbulo medio. Se observa un nódulo pulmonar no calcificado, de 3 mm, en el segmento lingular superior, en este nódulo descrito no se logra determinar la presencia de realce dado su pequeño tamaño. Aorta y arteria pulmonar de calibre normal. Corazón de tamaño normal. No observo alteraciones pericárdicas. No hay derrame pleural.

Impresión diagnóstica:
Nódulo pulmonar no calcificado en língula, probablemente benigno, de estimarse necesario un control con tomografía computada se sugiere realizar en un plazo no inferior a 12 meses. Múltiples granulomas calcificados en lóbulo superior derecho y lóbulo medio, el de mayor tamaño correspondiente a opacidad visible en radiografía reciente.